TC DE TÓRAX
DESCRIPCIÓN DE HALLAZGOS: Examen técnicamente adecuado, con buena opacificación de la arteria pulmonar y sus ramas. Defecto de lleno sugerente de trombo de aspecto agudo del segmento basal medial del LID. No observo otras imágenes en el árbol arterial pulmonar compatibles con trombos. Tronco de la arteria pulmonar de 28 mm de diámetro, presenta mayor calibre que aorta ascendente. Cámaras cardiacas con aumento relativo del VD, con relación VD/VI mayor a 1, septo interventricular plano y leve reflujo hacia vena cava inferior. Grandes vasos mediastínicos sin alteraciones. Pequeña placa calcificada del arco aórtico. Adenopatía de 10 mm en la región paratraqueal inferior derecha. No se observan otros linfonodos mediastínicos aumentados de tamaño. Superficies pleurales y pericardio sin alteraciones. Árbol traqueo-bronquial principal permeable. Se observa un patrón de ocupación del espacio aéreo macronodular ubicadas principalmente en la región periférica de ambos campos pulmonares de mayor magnitud a derecha, asociadas a algunos micronódulos de distribución centrolobulillar y otras áreas de consolidación en la región superior del lóbulo medio y en ambas regiones basales posteriores periféricas, con algunas áreas de respeto peri lobulillar. Esqueleto torácico sin lesiones traumáticas ni infiltrativas evidentes. Vesícula sobre distendida, mide 12 cms de lomgitud, asociado a engrosamiento parietal e imágenes de cálculos cálcicos en su interior.
IMPRESIÓN: Tromboembolismo pulmonar agudo segmentario del LID, asociado a crecimiento del VD y aumento de tamaño de tronco de la arteria pulmonar, que pueden corresponder a signos de sobrecarga del VD y/o hipertensión pulmonar de base. Patrón macro y micro nodular principalmente periférico en ambos campos pulmonares con áreas de condensación que presentan respeto perilobulillar que pueden corresponder a una neumonía organizada. Controlar Adenopatía mediastínica. Sobre distensión y engrosamiento parietal vesicular sugerentes de colecistitis aguda litiásica. Se sugiere evaluar dirigidamente con ecografía.